HALLAZGOS: Examen técnicamente adecuado, con buena opacificación de la arteria pulmonar y sus ramas. No se observan defectos de llene en el árbol arterial pulmonar compatibles con trombos. Tronco de la arteria pulmonar de 27 mm de diámetro. Ateromatosis aortica y de vasos supraaórticos. Catéter de hemodialíasis con extremo distal en auricular derecha, sin colecciones ni trombos en su trayecto. Aumento de tamaño de las camaras cardiacas izquierdas. Relación VD/VI < 1. Leve derrame pericárdico. Ateromatosis coronaria. No observo adenopatías mediastínicas. Derrame pleural bilateral leve a derecha con tabicaciones y mínimo a izquierda Vía aérea central permeable con algunos secreciones en traquea. Pulmones adecuadamente insuflados, sin imágenes de condensación ni nodulos sospechosos. Nódulo centrolobulillar periférico en vidrio esmerilado de 4 mm en lóbulo superior izquierdo (imagen 63). Atelectasias subsegmentarias en lóbulo medio, língula y ambos lóbulos inferiors. Tenue engrosamiento septal liso en ambos lóbulos inferiores. Esqueleto torácico sin lesiones. Hernia de Bochdalek izquierda sin signos de complicación. Aumento de volumen tiroideo con nodules de hasta 31 mm.
IMPRESIÓN: Examen sin evidencias de tromboembolismo pulmonar. Cardiomegalia dependiente de las cavidades izquierdas. Signos de edema intersticial. Derrame pleural bilateral leve. Leve derrame pericárdico. Bocio multinodular.